TC de tórax
Hallazgos: Árbol traqueo-bronquial principal permeable. Pulmones adecuadamente insuflados, sin imágenes de condensación. Nódulo calcificado de 6 mm en segmento lateral de lóbulo superior izquierdo, sin cambios. Nódulo de 5 mm en lóbulo medio, sin cambios. En ambas bases se observan focos parcheados, confluentes de atenuación en vidrio esmerilado, de predominio periférico, asociado a algunos quistes de paredes irregulares. No observo panalización categórica. Persiste leve a moderado enfisema paraseptal y centrolobulillar, de predominio periférico en tercio medio y superior y en los segmentos posteriores; con presencia de bulas bilaterales, la de mayor tamaño a izquierda. Superficies pleurales lisas, no se observa derrame pleural. Corazón de tamaño normal. No se observa derrame pericárdico. Grandes vasos mediastínicos de trayecto y calibre normales. Placas calcificadas parietales en aorta, marginales. No se observan linfonodos mediastínicos aumentados de tamaño. Esqueleto torácico sin lesiones traumáticas ni destructivas, con leves cambios degenerativos multisegmentarios.
Impresión diagnóstica: Moderado enfisema pulmonar. Enfermedad pulmonar difusa compatible con enfermedad intersticial relacionada al tabaco (DIP) sin cambios significativos al comparar con estudio previo. Discreta ateromatosis aórtica.